TC de tórax
Antecedentes clínicos de Ca gástrico operado en control. Se dispone de tomografía computada previa del 13 de diciembre del 2018 para comparar. Hallazgos. Ascenso diafragmático derecho. Tráquea y bronquios de calibre normal, permeables. No se han agregado nódulos pulmonares ni áreas de condensación. No se observa derrame pleural. Corazón sin variación. Arteria pulmonar de 27 mm. Aorta de calibre y trayecto normales, con placas de ateroma parcialmente calcificadas en las paredes. Tronco vasculares supraaórticos de calibres normales. No se han agregado adenopatías en mediastino. Catéter de quimioterapia yugular derecho con extremo distal en vena cava superior. Esofagoyeyunoanastomosis. No se han agregado lesiones óseas.
Impresión: Examen sin evidencias de diseminación al tórax por su enfermedad de base. No hay variación respecto del control previo.